TC de tórax
Hallazgos: Examen limitado por artefacto de movimiento respiratorio y adquisición en espiración. Vía aérea principal permeable. No se observa focos de condensación. Vidrio esmerilado bilateral que impresiona dado por hipoinsuflación. No se observa nódulos pulmonares mayores de 4 mm. Pequeño nódulo de 3 mm en el segmento anterior del lóbulo superior izquierdo (imagen 116). No se observa derrame pleural. Grandes vasos mediastínicos permeables y de calibre conservado. Calcificaciones parietales aórticas y en troncos supraaórticos. Calcificaciones en el plano valvular aórtico. Corazón de tamaño normal. Extensas calcificaciones en arterias coronarias. No se observa derrame pericárdico. Linfonodos mediastínicos de tamaño normal. Tiroides heterogénea, con nódulos hipodensos bilaterales, el mayor de 16 mm a izquierda. Esqueleto torácico sin lesiones destructivas.
Impresión: Ateromatosis aortocoronaria y de troncos supraaórticos. Nódulos tiroideos bilaterales.